Informe de TC de tórax
Hallazgos: Árbol tráqueo-bronquial principal permeable. Nódulo a alargado de 6 mm no calcificado en el lóbulo superior izquierdo, que corresponde a una de las lesiones nodulares del estudio previo, significativamente de menor tamaño. Los otros nódulos pulmonares ya no son visibles. Opacidad parenquimatosa aplanada en lóbulo inferior izquierdo. No observo derrame pleural ni pericárdico. En el mediastino ya no se observa adenopatías. Corazón de tamaño normal. Grandes vasos mediastínicos de calibre y trayecto conservado.
Impresión diagnóstica: Pequeño nódulo de lóbulo superior izquierdo, ha disminuido de tamaño. La mayoría de las lesiones nodulares descritas en estudio previo ya no son visibles, así como tampoco adenopatías mediastínica.